TC de tórax
Descripción de hallazgos: Árbol traqueo-bronquial principal permeable. Pulmones sin imágenes de condensación. Se mantiene opacidad nodular en vidrio esmerilado, de iguales dimensiones que estudio previo (5 mm de diámetro) en el segmento apical del lóbulo superior derecho. No se observa otros nódulos sospechosos. Imágenes pleuropulmonares apicales derechas, sin cambios. Superficies pleurales y pericardio sin alteraciones. Corazón de tamaño normal. No hay representación de la vena yugular interna izquierda, posiblemente por secuelas de trombosis. Restantes vasos mediastínicos de trayecto y calibre normales. El tronco de la arteria pulmonar mide 23 mm. Ateromatosis cálcica de la aorta y de las arterias coronarias. No se observa linfonodos mediastínicos aumentados de tamaño. Reservorio de quimioterapia subcutáneo en la región pectoral derecha, con extremo distal en vena cava superior. Espondilosis dorsal. No se observa lesiones óseas agresivas.
Impresión: Pequeño nódulo en el lóbulo superior derecho, sin cambios respecto a estudio previo. Ateromatosis aorto-coronaria.